Hallazgos:
Árbol traqueo-bronquial principal permeable. Leve engrosamiento de las paredes bronquiales. Extenso enfisema centrolobulillar de distribución homogénea. Tenues densidades centrolobulillares en lobulos superiores.. Nódulo pulmonar solido de 2 mm en el segmento anterior del LSD (imagen 102). Dos nódulos pulmonares en vidrio esmerilado en el LSD, de 4 y 7 mm (imagen102, 147) No se observa derrame pleural. Corazón de tamaño normal. Calcificación del plano valvular aórtico y anillo mitral. Atteromaosis calcia aortica, vasos supraaórticas y de arterias coronarias. Grandes vasos mediastínicos de trayecto y calibre normales. No se observan linfonodos mediastínicos aumentados de tamaño. Hernia hiatal por deslizamiento. En las imágenes del hemiabdomen superior visible de observa ambos riñones disminuidos de tamaño, con disminución del grosor parenquimatosos y adelgazamiento corticales focales de ambos riñones. Quiste renal del tercio superior izquierda, mide 25 mm, homogéneo, de densidad liquida. Espondilosis dorsal multisegmentarias,

Impresión:
Extenso enfisema pulmonar centrolobulillar y signos de bronquiolitis respiratoria asociada a tabaquismo. Pequeños nódulos pulmonares en vidrio esmerilado. Moderada ateromatosis aorto-coronarias. Hernia hiatal por deslizamiento.